Tomografía computada de tórax

Antecedentes clínicos de observación tromboembolismo pulmonar. EPOC descompensado. Insuficiencia cardíaca descompensada. Se dispone de tomografía computada previa del 31 de julio del 2014 para comparar. Hallazgos. Se explora dirigidamente el territorio de la arteria pulmonar y ramas principales. Todos los vaso explorados presentan adecuado llene con el contraste, sin defectos endoluminales sugerentes de tromboembolismo. Arteria pulmonar dilatada y ramas principales, de 36 mm. No ha variado respecto del control previo. Persiste dilatación ventricular y auricular derechas, con ventrículo de 49 mm y leve hipertrofia. Ventrículo izquierdo no dilatado. No se observa derrame pericárdico en el presente examen. Aorta de calibre normal, con pequeñas placas de ateroma calcificadas en las paredes. Tronco vasculares supraaórticos permeables. Tráquea y bronquios principales permeables. Múltiples secreciones traqueobronquiales y leve engrosamiento bronquial difuso. Persisten algunos tapones mucosos bronquiolares. Importante enfisema destructivo avanzado, determinando bullas subpleurales bilaterales de hasta 8 cm, que no evidencian incremento de tamaño respecto del control previo. No se han agregado áreas de condensación ni lesiones nodulares pulmonares. Leve vidrio esmerilado difuso de parénquima pulmonar remanente sin variación. Persisten pequeños nódulos pulmonares bilaterales de 2 mm, algunos calcificados, estables. No se han agregado adenopatías en mediastino. No se observan lesiones óseas destructivo.

Impresión:
Examen sin evidencias de tromboembolismo pulmonar. Signos de hipertensión pulmonar asociado a sobrecarga de cavidades cardíacas derechas, sin variación. Extenso enfisema destructivo avanzado y cambios inflamatorios de la vía aérea, sin cambios. No se observa derrame pericárdico en la actualidad.